TC de tórax
Descripción de hallazgos: Árbol traqueo-bronquial principal permeable. Se observan al menos 5 nódulos pulmonares que miden hasta 8 mm, bilaterales, en lóbulos superiores e inferiores y los de mayor tamaño presentan un centro cavitado. Pulmones adecuadamente insuflados, sin imágenes de condensación. Pericardio sin alteraciones. Corazón de tamaño normal. Grandes vasos mediastínicos de trayecto y calibre normales. No se observan linfonodos mediastínicos mayores de 10 mm. Esqueleto torácico sin lesiones traumáticas ni infiltrativas evidentes.
Impresión: Nódulos pulmonares bilaterales, algunos cavitados, de aspecto sospechoso y que dado los antecedentes se sugiere controlar.